Hallazgos:
Árbol tráqueo-bronquial principal permeable. Grandes vasos mediastínicos de trayecto y calibre normal. Opacidades pulmonares difusas extensas parcheadas en vidrio esmerilado, de predominio periferico, asociadas a engrosamiento septal interlobulillar, especialmente en las regiones posteriores y a leve dilatación bronquiolar en los lóbulos inferiores. El parénquima no comprometido visualmente impresiona menos del 25%. Bandas parenquimatosas periféricas paralelas a la pleura en los lóbulos inferiores. No observo imágenes de condensación. Nódulo sólido de 6 mm en el segmento basal lateral del lóbulo inferior derecho. No se observa derrame pleural. No se observa linfonodos mediastínicos aumentados de tamaño. Corazón de tamaño normal. Calcificaciones discales de T7-T8, T8-T9 y T10-T11. Sin lesiones óseas de carácter agresivo.

Impresión diagnóstica:
Compromiso pulmonar multifocal extenso, según lo descrito, concordante con la evolución de una neumonía viral. Nódulo pulmonar del lóbulo inferior derecho, de naturaleza indeterminada